Tomografía computada de tórax

Antecedentes:
Dolor torácico en estudio. EPOC. DM 2.

Hallazgos:
Examen técnicamente adecuado, con buena opacificación de la arteria pulmonar y sus ramas. No se observan defectos de llene en el árbol arterial pulmonar compatibles con trombos. Tronco de la arteria pulmonar de 24 mm de diámetro. Cámaras cardiacas de tamaño conservado, con relación VD/VI < 1. Leve cantidad de líquido y engrosamiento pericárdico. Grandes vasos mediastínicos sin alteraciones. Como variante anatómica se identifica arteria vertebral izquierda que se origina directamente del arco aórtico. Mínima ateromatosis aórtica. Pequeño linfonodo de 4 mm en la cadena mamaria izquierda. Superficies pleurales sin alteraciones. Árbol traqueo-bronquial principal permeable. Leve engrosamiento de las paredes bronquiales de forma difusa. Tenues opacidades nodulares centrolobulillares y peribronquiales en lóbulos superiores Pequeños nódulos centrolobulillares con morfología de "árbol en brote" en los lóbulos superior derecho y medio. No se observa imágenes de condensación Quistes enfisematosos en el segmento apicoposterior del lóbulo superior izquierdo y en el segmento posterior del lóbulo superior derecho de 15 y 23 mm respectivamente. Esqueleto torácico sin lesiones traumáticas ni destructivas. Cambios degenerativos de columna dorsal. Quiste renal derecho

Impresión diagnóstica:
Examen sin hallazgos sugerentes tromboembolismo pulmonar. Engrosamiento y leve cantidad de líquido pericárdico. Signos de bronquiolitis infecciosa leve. Ateromatosis aórtica